Informe de TC de tórax

Hallazgos:
Tráquea, bronquios fuentes y bronquios segmentarios a izquierda permeables. A nivel del bronquio intermedio a derecha, existe una disminución de calibre de la vía área con obliteración hacia distal, determinando atelectasia completa del lóbulo medio y del lóbulo inferior. El lóbulo superior derecho presenta permeble sólo el bronquio segmentario para el segmento apical, el cual también se encuentra disminuido de calibre en su emergencia, identificándose a nivel parenquimatoso en este segmento enfisema paraseptal e imágenes parcheadas de condensación. Los bronquios segmentarios para el segmento anterior y posterior de dicho lóbulo no son identificables en el presente estudio. En el parénquima pulmonar a izquierda se observa escaso enfisema paraseptal apical e imágenes densas lineales irregulares parenquimatosas en língula y lóbulo inferior, que respetan la periferia pulmonar. Impresiona existir un engrosamiento difuso de la pleura parietal derecha, sin elementos de nodularidad en este estudio no contrastado, el cual determina dos lóculos con contenido hipondenso hacia el ápice pulmonar izquierdo, los cuales confluyen hacia el aspecto basal del campo pulmonar. Corazón de tamaño conservado, con derrame pericardico de escasa cuantìa. . Dilatación del tronco de la arteria pulmonar, mide hasta 35 mm. Restantes grandes vasos mediastínicos de trayecto y calibre normales. Ateromatosis cálcica de vasos supraaórticos, cayado aórtico y de arterias coronarias. Adenopatías páratraqueales inferiores derechas Esqueleto torácico sin lesiones. Costillas cervicales bilaterales fusionadas a las primeras costillas en forma bilateral.

Impresión:
Obstrucción de la vía aérea a nivel del bronquio intermedio determinando atelectasia completa del lóbulo medio e inferior y parcial del lóbulo superior derecho, asociado a extenso derrame loculado con discreto engrosamiento pleural. Enfisema paraseptal apical bilateral. Focos de condensación apicales derechos e imágenes lineales densas basales izquierda, que pueden estar en contexto de cuadro inflamatorio-infeccioso. Considerar en el diagnóstico diferencial neumonia organizada. Controlar. Dilatación del tronco de la arteria pulmonar, que podría estar en contexto de hipertensión pulmonar. Ateromatosis aortica, supraaortica y de vasos coronarios. Adenopatias mediastínicas.